Hallazgos:
Árbol traqueo-bronquial principal permeable, con algunas secreciones traqueales y en el bronquio fuente derecho. Tubo traqueal a 52 mm de la carina. Atelectasia parcial de los lóbulos inferiores, sin cambios. No han aparecido focos de condensación ni nódulos sospechosos. Enfisema paraseptal y centrolobulillar pulmonar bilateral sin cambios. Ha progresado levemente el derrame pleural bilateral, de moderada cuantía. No se observa derrame pericárdico. Corazón de tamaño normal. Aumento de calibre de la aorta ascendente hasta 44 mm en la región tubular y 40 mm en el cayado, sin variaciones. Resto de los grandes vasos mediastínicos permeables y de calibre normal. Regular opacificación de la arteria pulmonar, en estas condiciones, no se identifica defectos de llene evidentes del tronco de la arteria pulmonar ni de sus ramas principales. No se observa linfonodos mediastínicos aumentados de tamaño. Vías venosas en vena cava superior. Esqueleto torácico sin lesiones destructivas ni infiltrativas evidentes. Catéteres yugulares derecho e izquierdo con extremos distales en vena cava superior. Se ha instalado una sonda enteral con extremo avanzado a abdomen.

Impresión:
Derrame pleural bilateral, de leve mayor cuantía. Atelectasia parcial de los lóbulos inferiores. Resto del examen sin cambios significativos.